Informe de TC de tórax
Hallazgos: Traquea y bronquios permeables, de calibre conservado. Parénquima pulmonar de estructura normal. Pequeña condensación y disminución de volumen en el segmento basal antero-medial del lóbulo inferior izquierdo, periférica. No se observan nódulos pulmonares mayores de 3 mm. No se observa derrame pleural. Grandes vasos mediastínicos de trayecto y calibre conservado. Corazón de tamaño normal. Pericardio sin alteraciones. Linfonodos hiliares y mediastínicos de tamaño normal. No se observan lesiones óseas destructivas.
Impresión: Pequeño foco de condensación y atelectasia en lóbulo inferior izquierdo.